TC de tórax

Descripción de hallazgos:
Extenso derrame pleural bilateral con atelectasia del lóbulo inferior izquierdo y de los segmentos basales del lóbulo inferior derecho. Se observan nódulos y masas extrapulmonares derechas, la de mayor tamaño de 6 x 5 cm, que se extienden al tejido subcutáneo de la pared torácica. Lesión lítica de la sexta costilla derecha, con componente de partes blandas asociado. Adenopatías mediastínicas, paravertebrales y axilares . Corazón de tamaño normal. No hay evidencia de derrame pericárdico. En el parénquima pulmonar destaca la presencia de la densidad reticular intralobulillar periférica y en vidrio esmerilado que compromete el segmento anterior del lóbulo superior derecho. Vasos mediastínicos presentan trayecto y calibre normal. Catéter venoso yugular derecho con extremo en aurícula derecha. Sonda enteral con extremo distal infradiafragmático. Incidentalmente se observan al menos 5 masas en el lóbulo hepático izquierdo, hipodensas y bien definidas, la de mayor tamaño de 7 cm. Se alcanza a visualizar parcialmente los riñones aumentados de tamaño y difusamente hipodensos.

Impresión:
Los hallazgos descritos a nivel hepático, renal, mediastínico y de pared torácica son sospechosos de linfoma. Moderado derrame pleural bilateral. Opacidades en vidrio esmerilado y de relleno alveolar apicales inespecíficas